TOMOGRAFÍA COMPUTADA DE TÓRAX
DESCRIPCIÓN DE HALLAZGOS: Árbol traqueo-bronquial principal permeable. No se observa imágenes de condensación ni nódulos. En espiración, se identifica algunas áreas de atrapamiento aéreo en el lóbulo inferior izquierdo. Superficies pleurales y pericardio sin alteraciones. Corazón de tamaño normal. Leve desviación del mediastino el corazón a izquierda Grandes vasos mediastínicos de trayecto y calibre normales. No se observa linfonodos mediastínicos aumentados de tamaño. Pectus excavatum con disminución asimétrica del diámetro anteroposterior del tórax con ligera concavidad anterior de los arcos costales y cartílagos costales anteriores bilateral. Rotación antihoraria del cuerpo del esternón de 24°. El índice de Haller es de 4.1 Resto del esqueleto torácico sin otras alteraciones ni lesiones traumáticas o infiltrativas evidentes.
IMPRESIÓN: Pectus excavatum. Áreas de atrapamiento aéreo en el lóbulo inferior izquierdo.